TC de tórax
Antecedentes clínicos: Síndrome febril en estudio. Accidente cerebrovascular. Obs neumonía.
Descripción de hallazgos: Vía aérea permeable. Extensos focos de vidrio esmerilado y relleno alveolar bilateral mayor en las regiones superiores con respeto relativo de la periferia pulmonar. No se observa engrosamiento intersticial. Derrame pleural bilateral mayor derecha, sin signos de loculación. Aorta de trayecto y calibre conservado. Placas de ateroma en la pared aórtica y arterias coronarias. Corazón de tamaño normal. Gruesas calcificaciones en la válvula aórtica. Linfonodos hiliares y mediastínicos levemente aumentados de tamaño, posiblemente reactivos. Estructura ósea sin lesiones destructivas o infiltrativas. Cambios degenerativos de columna dorsal. Quistes renales. Sonda enteral avanzada al abdomen.
Impresión: Extensas opacidades pulmonares bilaterales que pueden estar en contexto de un compromiso inflamatorio o edema. Derrame pleural bilateral. Valvulopatía aórtica.